Informe de TC de tórax
Hallazgos: Marcapaso pectoral derecho con electrodos ingresando por vena subclavia derecha y que pasa por la vena cava, con extremos en orejuela derecha y ventrículo. Vena cava derecha y yugular permeables. A izquierda se observa una vena cava persistente que drena en el seno coronario, el cual se observa dilatado. Ausencia del tronco braquiocefálico izquierdo (vena innominada). No se observan imágenes de trombosis. Leve estenosis de vena cava superior derecha. Grandes vasos arteriales de trayecto y calibre conservado. Corazón de tamaño normal. Pericardio sin alteraciones. Linfonodos hiliares y mediastínicos normales. Tráquea y bronquios permeables. Parénquima pulmonar de estructura normal, sin focos de condensación o nódulos. No se observa derrame pleural.
Impresión diagnóstica: Marcapaso pectoral derecho con electrodos en aurícula y ventrículo. Doble vena cava superior (vena cava izquierda persistente) con involución de vena innominada Leve estenosis de vena cava derecha.